Tomografía computada de tórax

Descripción de hallazgos:
Árbol traqueo bronquial principal permeable. Persisten nódulos pulmonares bilaterales, los que han aumentado levemente de tamaño entre 1 y 2 mm. P.ej. el nódulo ubicado en el segmento basal lateral derecho mide 13.2 cm y previamente 11.2 cm (imagen 189). Nódulo en el segmento basal posterior el lóbulo inferior izquierdo mide 12.4 mm, en estudio previo media 9.5 (imagen 198). No se observa imágenes de condensación. Leve enfisema paraseptal en los lóbulos superiores. No se identifica derrame pleural. Grandes vasos mediastínicos de calibre y trayecto conservado. Corazón de tamaño normal. Ateromatosis coronaria. Pericardio sin alteraciones. Adenopatía paracardiaca derecha, de menor tamaño que en estudio previo. Adenopatías en cadena mamaria derecha y periesofágicos bilaterales de hasta 6 mm. Reservorio de quimioterapia en región pectoral derecha con extremo distal en vena cava superior. Foco esclerótico en el arco anterior del quinto arco costal derecho, sin cambios. Calcificación del ligamento longitudinal anterior.

Impresión:
Control de nódulos pulmonares, de leve mayor tamaño que en estudio previo. Adenopatías paracardíacas derechas y en cadena mamaria interna derecha sin cambios. Enfisema pulmonar.